Tomografía computada de tórax
Hallazgos: Vía aérea central principal permeable. Pulmones poco insuflados. Opacidades en vidrio esmerilado bilaterales de predominio peribroncovascular y en regiones centrales, siendo mayores en lóbulos superiores y en regiones medias. Pequeñas opacidades centrolobulillares periféricas en segmentos apicales de ambos lóbulos superiores, que muestran discreta configuración de tipo árbol en brote. Disminución de volumen de ambos lóbulos inferiores, con atelectasias subsegmentarias bibasales. No se observan focos de condensación ni nódulos sospechosos mayores de 5 mm. Pequeños nódulos calcificados derechos. Nódulo subpleural de 4 mm en lóbulo superior derecho (imagen 105), inespecífico. Corazón aumentado de tamaño, con dilatación de cavidades derechas. Tronco de la arteria pulmonar levemente dilatado, mide 34 mm. Aorta torácica de calibre normal, con ateromatosis mixta en el arco y porción descendente. Troncos supraaórticos de configuración habitual, con placas mixtas en el origen de la arteria subclavia izquierda. Pericardio fino, sin derrame. Derrame pleural bilateral, leve a derecha y laminar a izquierda. No identifico linfonodos mediastínicos mayores de 10 mm. Pequeños linfonodos prevasculares y paracardíacos 7 mm. Fractura con aplastamiento del cuerpo vertebral T7. Fractura del cuerpo del esternón, con signos de mal consolidación. Múltiples fracturas en arcos costales anteriores bilaterales y posteriores izquierdos, algunas desplazadas. Varices esofágicas.
Impresión: Pequeñas nódulos centrolobulillares bilaterales, de posible origen inflamatorio infeccioso. Se asocian algunas opacidades en vidrio esmerilado bilaterales que si bien pueden ser causa inflamatoria infecciosa, también podrían ser de origen congestivo. Dilatación de cavidades derechas y del tronco arterial pulmonar, pueden traducir hipertensión pulmonar. Ateromatosis aórtica y de troncos supraaórticos. Leve derrame pleural bilateral. Fracturas de aspecto no reciente de un cuerpo vertebral dorsal, cuerpo del esternón y costales bilaterales. Varices esofágicas.